TOMOGRAFÍA COMPUTADA DE TÓRAX
DESCRIPCIÓN DE HALLAZGOS: Seguimiento cáncer de ovario operado. Se compara con examen de abril de 2015. Hallazgos. Vía aérea principal permeable. No se observa focos de condensación. Persiste un nódulo sólido de 5 mm en el segmento lateral del lóbulo medio sin cambios significativos. No han aparecido nuevos nódulos. Grandes vasos mediastínicos permeables y de calibre normal. Corazón de tamaño normal. Reservorio subcutáneo pectoral izquierdo con catéter con extremo distal en vena cava superior. Linfonodos mediastínicos de tamaño normal. Esqueleto torácico sin lesiones destructivas.
IMPRESIÓN: Nódulo sólido del lóbulo medio estable en tamaño.